TC de tórax
Hallazgos: Árbol traqueo-bronquial principal permeable. Secreciones bronquiales de menor magnitud que en estudio anterior. Leve dilatación bronquial cilíndrica en el segmento apicoposterior del lóbulo superior izquierdo. Opacidades en vidrio esmerilado y de ocupación del espacio aéreo de distribución peribronquial en el lóbulo superior izquierdo y en relación a la dilatación bronquial previamente descrita. También se observan escasas opacidades de similares características en el segmento superior del lóbulo inferior izquierdo No se observan focos de condensación. Leve enfisema paraseptal en regiones superiores de ambos pulmones, sin cambios significativos. En los cortes en espiración se observan signos de atrapamiento aéreo en los lóbulos inferiores. Superficie pleural y pericardio sin alteraciones. Corazón de tamaño normal. Aorta torácica y arteria pulmonar de calibre conservado. Pequeña calcificación en el tronco venoso braquiocefálico izquierdo y en la unión yugulo subclavia derecha secuela de una trombosis previa. Catéter venoso central con extremo distal en aurícula derecha. Timo prominente. No se observan linfonodos mediastínicos aumentados de tamaño. Esqueleto torácico sin lesiones traumáticas ni infiltrativas.
Impresión: Leve dilatación bronquial cilíndrica en el lóbulo superior izquierdo. Opacidades peribronquiales de aspecto inflamatorio en el lóbulo superior izquierdo y en relación a la dilatación bronquial descrita. Leve enfisema pulmonar paraseptal sin variaciones. Hallazgos sugerentes de obstrucción de la vía aérea distal.